Descripción de hallazgos: Sospecha de melanoma metastásico. Hallazgos. Vía aérea principal permeable. No se observa focos de condensación. Banda atelectásica basal izquierda. Varios nódulos pulmonares sólidos de distribución aleatoria, de distintos tamaños, (en número mayor a 10) los de mayor tamaño en el segmento apical del lóbulo superior derecho de 11 mm, en el segmento apicoposterior del lóbulo superior izquierdo adosado a la pleura mediastínica de 11 mm, en el segmento posterior del lóbulo superior derecho de 4 mm, en el segmento medial del lóbulo medio de 5 mm y en el segmento superior del lóbulo inferior izquierdo paracisural de 5 mm. No se observa derrame pleural ni nódulos pleurales. Aumento de tamaño difuso de la glándula tiroides, con nódulos y calcificaciones bilaterales, con leve extensión del mediastino superior, determina leve disminución del calibre del lumen de la tráquea. Grandes vasos mediastínicos permeables y de calibre conservado. Algunas placas de ateroma parietales aórticas. Corazón de tamaño normal, no se observa derrame pericárdico. Linfonodos paratraqueales inferiores derechos de 12 mm y paraesofágicos de hasta 10 mm. Pequeña hernia hiatal por deslizamiento. Sin lesiones óseas de carácter agresivo. Pequeño nódulo vascularizados en el tejido adiposo subcutáneo de la región dorsal superior izquierda y preesternal y nódulo de 7 mm vascularizado entre los músculos pectorales derechos.
Impresión: Nódulos pulmonares bilaterales, sugerentes de implantes secundarios. Adenopatías mediastínicas. Nódulo sólido pectoral derecho y pequeños nódulos subcutáneos dorsales y pectoral, que pueden corresponder a implantes secundarios. Bocio nodular endotorácico. Ateromatosis aórtica.